Informe de TC de tórax

Descripción de hallazgos:
Dos pequeños nódulos paracisurales del segmento anterior del lóbulo superior derecho sin cambios con respecto a examen previo de Junio 2006. No se han agregado otros nódulos pulmonares. No se observa linfonodos mediastínicos aumentados de tamaño. Remanente tímico en mediastino anterior sin variaciones. No se observan linfonodos mediastínicos aumentados de tamaño. Cámaras cardíacas de tamaño normal. Catéter de quimioterapia ingresando por subclavia derecha con su extremo distal hacia vena yugular.

Impresión:
Control de osteosarcoma. Pequeños nódulos pulmonares paracisurales estables en tamaño.